Hallazgos: Árbol traqueo-bronquial principal permeable. Marcado aumento difuso del tamaño de glándula tiroides con extensión intratorácica, determinando desplazamiento y compresión de la tráquea a nivel de su tercio superior, objetivando una estenosis de al menos un 60% de su área de sección, con una extensión aproximada 42 mm. El parénquima tiroideo es de aspecto heterogéneo, con algunas calcificaciones y lesiones nodulares hipodensas en su espesor. No se observa imágenes de condensación ni nódulos pulmonares sospechosos. Superficies pleurales y pericardio sin alteraciones. Corazón de tamaño normal. Grandes vasos mediastínicos de calibre conservado. No se observa adenopatías mediastínicas, hiliares ni axilares. Calcificación del ligamento longitudinal posterior a nivel de T7, que protruye levemente hacia dorsal e impronta el canal raquimedular. Cambios degenerativos en columna dorsal. Lesión ósea hipodensa con calcificación central en escápula derecha, de bordes definidos, discretamente expansiva y que mide aproximadamente 8 mm.
Impresión: Bocio multinodular con extensión intratorácica y que determina estenosis traqueal. Lesión ósea escapular derecha que dado sus características puede corresponder dentro de las posibilidades a un lipoma intraóseo. Considerar evaluar con RM para adecuada caracterización. Calcificación del ligamento longitudinal posterior, con discreta protrusión e impronta del canal raquídeo.